TC de tórax
Antecedentes clínicos: Dolor, tope inspiratorio izquierdo, dímero D elevado, descartar TEP.
Descripción de hallazgos: Adecuado contraste de la arteria pulmonar y sus ramas. No se observa defectos de llene sugerentes de trombos. El tronco arteria pulmonar es de calibre normal, mide 28 mm. Corazón de tamaño conservado, no se observa derrame pericárdico ni trombos intracavitarios. Aorta torácica de calibre normal. No se identifica adenopatías mediastínicas. No se observa derrame pleural. Vía aérea principal permeable. Finas bandas atelectásicas bibasales. No se identifica nódulos sospechosos. Esqueleto torácico sin lesiones traumáticas destructivas.
Impresión: Sin evidencias de tromboembolismo pulmonar.